INFORME DE TC DE TÓRAX

HALLAZGOS:
Árbol tráqueo-bronquial principal permeable. Grandes vasos mediastínicos de trayecto y calibre normal. Ateromatosis aórtica y de arterias coronarias. Nódulo de 5 mm. subpleural en el segmento anterior del lóbulo superior derecho, sin cambios Nódulo de 6 mm. subpleural en segmento lateral del lóbulo medio, sin cambios Nódulos menores de 4 mm. subpleural en segmentos basales LID, sin cambios. Moderado derrame pleural izquierdo con componente cisural, asociado a engrosamiento y captación pleural. Presenta leve disminución respecto a control previo. Atelectasia de segmentos adyacentes. Masa mediastínica anterior y múltiples adenopatías mediastínicas sin cambios. Corazón de tamaño normal.

IMPRESIÓN:
Leve disminución del derrame pleural izquierdo, con algunos signos de loculación. Resto sin variaciones significativas.